HALLAZGOS:
Vía aérea principal permeable. No se observan imágenes de condensación. Nódulo subsólido de 5 mm en el segmento basal lateral del lóbulo inferior izquierdo, que no ha variado de tamaño respecto a examen previo. No se observa derrame pleural ni neumotórax. Grandes vasos mediastínicos de calibre y trayecto normales. Corazón de tamaño normal. Linfonodos mediastínicos de tamaño normal.

IMPRESIÓN:
Nódulo subsólido pulmonar izquierdo persistente, estable en tamaño.